Tomografía computada de tórax
Hallazgos: Árbol traqueo-bronquial principal permeable. Pulmones hipoinsuflados. No se observa focos de condensación. Imágenes nodulares paracisurales derechos de características de linfonodo típico, sin cambios respecto a estudio previo. Nódulos sólidos subpleurales en el lóbulo inferior derecho sin variación significativa respecto a estudio previo. No han aparecido nódulos sospechosos. Superficies pleurales y pericardio sin alteraciones. Corazón de tamaño normal. Grandes vasos mediastínicos de calibre conservados. No se observan linfonodos mediastínicos mayores de 10 mm. En el esqueleto torácico no se observan lesiones destructivas. Cambios degenerativos dorsolumbares. Calcificaciones en la glándula suprarrenal derecho.
Impresión: Nódulos pulmonares de comportamiento benigno, sin cambios.